HALLAZGOS:
Vía aérea principal permeable. Menor engrosamiento de las paredes bronquiales, principalmente en los lóbulos inferiores, con algunos tapones mucosos. Condensación nodular en relación a la banda pleuroparenquimatosa del lóbulo inferior derecho, de menor tamaño respecto a estudio previo, mide aproximadamente 24 mm. Focos de condensación asociados a vidrio esmerilado periférico en ambas bases pulmonar. Atelectasias subsegmentarias bibasales y del lóbulo medio. Algunos nódulos centrolobulillares en segmento superiores de ambos lóbulos pulmonares inferiores. Persiste la opacidad nodular en vidrio esmerilado de 9 mm (imagen 138) en el segmento anterior del lóbulo superior derecho, de similar tamaño que en estudio previo. Menor tamaño de la opacidad sólida retráctil de bordes irregulares en el segmento superior del LID, mide 8 mm (imagen 131). No se identifica derrame pleural ni pericárdico. Grandes vasos mediastínicos de trayecto y calibre conservados. Corazón de tamaño normal. Linfonodos mediastínicos menores de 10 mm. Reservorio de quimioterapia en región pectoral izquierda con catéter con extremo en vena cava superior. Persiste alteración difusa de la densidad del esqueleto torácico, con algunas áreas osteolíticas. Múltiples aplastamientos vertebrales, agregándose el cuerpo de T2 en control actual. Cemento en cuerpos vertebrales dorsales medios. Fractura de aspecto antiguo del cuerpo del esternón, sin cambios significativos. Imágenes quísticas hepáticas. Filtro de vena cava inferior.

IMPRESIÓN:
Focos de condensación bibasales. Disminución de tamaño de condensación nodular del lóbulo inferior derecho. Disminución de los signos inflamatorios de la vía aérea. Nódulo en vidrio esmerilado, sin cambios. Compromiso óseo difuso, con aplastamiento del cuerpo vertebral T2 y estabilidad de las restantes lesiones.